Descripción de hallazgos:
Examen técnicamente adecuado, con buena opacificación de la arteria pulmonar y sus ramas. No se observan defectos de llene en el árbol arterial pulmonar compatibles con trombos. Tronco de la arteria pulmonar de calibre normal, mide 17 mm a nivel de la bifurcación. Cámaras cardiacas de tamaño conservado, con relación VD/VI < 1. Grandes vasos mediastínicos de calibre y trayecto normales. ateromatosis aórtica mixta, predominantemente hipodensa. Adenopatías paratraqueales inferiores izquierdas, subcarinales, subaórticas, hiliares bilaterales y en la cadena mamaria izquierda, de hasta 15 mm, sin cambios. Superficies pleurales y pericardio sin alteraciones. Árbol traqueo-bronquial principal permeable. Estabilidad de los focos de condensación bilaterales conocidos, algunos marginados por tenue vidrio esmerilado.

Impresión diagnóstica:
Examen sin evidencias de tromboembolismo pulmonar. Estabilidad de los focos de condensación bilaterales y de las adenopatías mediastínicas e hiliares conocidas. Resto del examen sin cambios significativos.